Informe de TC de tórax
Hallazgos: Vía aérea principal permeable. No se observan imágenes de condensación. Finas bandas atelectásicas en el lóbulo inferior derecho. No se observa derrame pleural. En la región superior del hemitórax derecho paravertebral se observa un nódulo ovalado y bien delimitado de 2.6 cm, adyacente al canal raquideo, que en algunas zonas tiene hasta 100 UH. A izquierda se observa otro nódulo sólido de 3.1 cm de similares características con pequeñas calcificaciones en la periferia. Ambas lesiones tienen pocos cambios con uso de contraste EV Grandes vasos mediastínicos de calibre normal. Corazón de tamaño normal. Pequeñas calcificaciones en arterias coronarias. Linfonodos mediastínicos de tamaño normal. Pequeños nódulos hipodensos tiroideos bilaterales. Incurvación escoliótica de columna dorsal alta, de convexidad izquierda.
Impresión diagnóstica: Nódulos sólidos de la pared torácica de aspecto no agresivo, que por sus características pueden corresponder a lesiones de origen neurogénico (schwannoma o neurofibroma). Pequeños nódulos tiroideos.